Tomografía computada de tórax

Descripción de hallazgos:
Árbol tráqueo-bronquial principal permeable. Grandes vasos mediastínicos de trayecto y calibre normal. Nódulo de 3 mm de diámetro en el segmento apico posterior del lobulo superior izquierdo. Nódulo de 2 mm de diámetro en el segmento lingular. Nódulo con atenuación en vidrio esmerilado de 5 mm de diámetro en el segmento apical del lobulo superior derecho. No se observa derrame pleural. No se observa linfonodos mediastínicos aumentados de tamaño. Corazón de tamaño normal. Nódulo sólido de contorno polilobulado, de 3,7 cm. de diámetro en el cuerpo glandular mamario izquierdo, asociado a retracción y engrosamiento de la piel adyacente. Adenopatías axilares izquierdas de 1,2 y 1,4 cm. de diámetro. Nódulo de 2 cm. de diámetro en el lobulo tiroídeo derecho.

Impresión:
Pequeños nódulos pulmonares de naturaleza indeterminada. Nódulo mamario izquierdo de aspecto neoplásico. Adenopatías axilares. Nódulo tiroideo.